Descripción de hallazgos: Árbol traqueobronquial ni principal permeable. Condensación-atelectasias parciales de segmentos basales posteriores de ambos lóbulos inferiores, asociado a múltiples finas bandas atelectásicas bibasales. Leve engrosamiento septal liso en ambos ápices pulmonares. Leve derrame pleural bilateral. El tronco de la arteria pulmonar mide 32 mm de diámetro. Restantes grandes vasos mediastínicos de trayecto y calibre habitual. Corazón de tamaño normal, sin derrame pericárdico. No se observa linfonodos mediastínicos mayores de 10 mm. Estructura ósea sin lesiones de aspecto agresivo. Cambios degenerativos cervicales bajos y dorsales medios - bajos.
Impresión: Condensación-atelectasias segmentarias bibasales. Leve derrame pleural bilateral. Dilatación del tronco de la arteria pulmonar.